Antecedentes: Sonda de operación cardíaca.
Hallazgos: Tráquea y bronquios permeables, de calibre normal. Parénquima pulmonar sin focos de condensación ni nódulos sospechosos. No se observa derrame pleural. Aorta torácica y arteria pulmonar de calibre conservado. Placas de ateroma cálcicas en la pared aórtica que se distribuyen en la aorta ascendente, cayado de la aorta y aorta descendente. En la región inferior de la aorta ascendente de la calcificación es concéntrica y en la región superior las calcificaciones están ubicadas hacía anterior. Calcificaciones en arterias coronarias. Corazón aumentado difusamente de tamaño. La pared del VD observa a 7 mm del cuerpo esternal. La orejuela derecha se observa adyacente al cuerpo esternal separado de está por no mas de 4 mm. Electrodos epicárdicos abandonamos. No se observan adenopatías hiliares o mediastínicas. Cambios post cirugía de revascularización miocárdica. Suturas metálicas esternales.
Impresión diagnóstica: Cardiomegalia. Aterosclerosis aórtica y coronaria.